TC de tórax

Hallazgos:
Extenso enfisema de partes blandas de pared torácica y pared abdominal. Neumotórax moderado a izquierda, con tubo pleural ingresando a nivel de la pared costal lateral izquierda, con su extremo distal a nivel del ápice pulmonar. El trayecto del tubo previo a nivel de la pared torácica izquierda se observa con aire en su recorrido y presenta una amplia comunicación con la cavidad pleural. Escasas burbujas de gas en mediastino. Tráquea y bronquios principales permeables. Banda atelectásica en el lóbulo superior izquierdo. Opacidad nodular en segmento lingular inferior que puede corresponder a una lesión secundaria al drenaje pleural de acuerdo a lo visualizado en serie radiológica previa. Moderado derrame pleural bilateral asociado a condensaciones de aspecto pasivo. Vasos mediastínicos de calibre normal. Ateromatosis cálcica aórtica y de arterias coronarias. Se observan clips de revascularización coronaria. Alambres de esternotomía y electrodos de estimulación epipericárdicos. Corazón levemente aumentado de tamaño. Se observan linfonodos mediastínicos a nivel pretraqueal, prevascular y en ventana aortopulmonar de hasta 21 mm de diámetro.

Impresión:
Extenso enfisema de partes blandas de pared torácica y abdominal. Moderado neumotórax a izquierda. Ateromatosis cálcica aórtica y coronaria. Moderado derrame pleural bilateral.